Informe de TC de tórax

Hallazgos:
Aorta torácica de calibre y trayecto conservados en todos sus segmentos. Presenta ateromatosis parcialmente calcificada a nivel del cayado. Arterias bronquiales de hasta 1.5 mm. Tronco de la arteria pulmonar de 25 mm de diámetro. Corazón de tamaño normal. Linfonodos mediastínicos de tamaño normal. Superficies pleurales y pericardio sin alteraciones. Masas pulmonares los segmentos superior y medial del lóbulo inferior derecho, de 63 y 30 mm de diámetro, de mayor tamaño en examen previo de junio 2018. La masa de mayor tamaño genera amputación del bronquio segmentario a ese nivel. Múltiples tenues focos de vidrio esmerilado en el lóbulo medio y lóbulo inferior derechos, inespecíficos. Pequeños nódulos pulmonares bilaterales, no mayores de 5 mm. Mínimo enfisema centrolobulillar en lóbulos superiores. Reservorio de quimioterapia en región pectoral derecha, con extremo en vena cava superior. Lesión suprarrenal izquierda de 35 mm. Esqueleto torácico sin lesiones óseas destructivas. Secuela de fracturas costales derechas de cuarta y quinta costilla.

Impresión diagnóstica:
Masas pulmonares en lóbulo inferior derecho, de mayor tamaño, asociadas a focos de vidrio esmerilado que pueden corresponder a focos de hemorragia alveolar. Pequeños nódulos pulmonares. Mínimo enfisema pulmonar. Ateromatosis aórtica. Lesión suprarrenal izquierda.